TOMOGRAFÍA COMPUTADA DE TÓRAX
HALLAZGOS: Examen técnicamente adecuado, con buena opacificación de la arteria pulmonar y sus ramas. No se observan defectos de llene en el árbol arterial pulmonar compatibles con trombos. Tronco de la arteria pulmonar de 25 mm de diámetro. Cámaras cardiacas de tamaño conservado, con relación VD/VI < 1. Grandes vasos mediastínicos sin alteraciones. Aorta y troncos supraorticos con placas ateromatosas parcialmente calcificadas. No se observan linfonodos mediastínicos aumentados de tamaño. Linfonodos subcarinal e hiliar derecho calcificados de 13 mm y 8 mm respectivamente. Superficies pleurales y pericardio sin alteraciones. Tráquea y bronquios principales permeables. Dos nódulos calcificados de 3 mm en el segmento lateral del lóbulo medio. Ausencia del LID, asociado a contenido lineal denso en muñón bronquial, correlacionar con antecedentes quirurgicos. Pulmones insuflados, tenues opacidades nodulares en vidrio esmerilado en ambos campos, posiblemente inflamatorias. Esqueleto torácico sin lesiones.
IMPRESIÓN: Examen sin evidencias de tromboembolismo pulmonar. Aspecto de lobectomia inferior derecha, correlacionar con antecedentes. Adenopatías medíastinicas calcificadas. Ateromatosis aórtica.